Tomografía computada de tórax

Descripción de hallazgos:
Árbol traqueobronquial principal permeable. No se observa nódulos pulmonares mayores de 4 mm. No se observa imágenes de condensación. Superficies pleurales y pericardio sin alteraciones. No se observa derrame pleural. Corazón de tamaño normal. Grandes vasos mediastínicos de trayecto y calibre normales. No se observa linfonodos mediastínicos, axilares ni supraclaviculares aumentados de tamaño. Esqueleto torácico sin lesiones traumáticas ni infiltrativas evidentes. Pequeña hernia de Bockdalek derecha.

Impresión diagnóstica:
Sin hallazgos significativos.